TC de tórax

Descripción de hallazgos:
Arbol tráqueo bronquial principal permeable. Algunas secreciones endotraqueales. No se observa focos de condensación. Nódulo de 2 mm. en segmento anterior del lóbulo superior derecho. Nódulo de 2 mm. en segmento medial de lóbulo medio. Nódulo de 5 mm. calcificado en segmento posterior de lóbulo superior derecho. Nódulo de 2 mm. calcificado en segmento ápico posterior del lóbulo superior izquierdo. Nódulo de 4 mm. subpleural en segmento ápico posterior del lóbulo superior izquierdo. Nódulo de 5 mm. en segmento lingular inferior del lóbulo superior izquierdo. No se observa derrame pleural ni neumotórax. No se identifican linfonodos mediastínicos aumentados de tamaño. Corazón levemente aumentado de tamaño. Grandes vasos mediastínicos permeables, de calibre conservado. Se observan calcificaciones parietales en aorta y en los vasos supraaórticos. Dilatación del esófago con hernia hiatal por deslizamiento con fondo y parte del cuerpo en situación intratorácica. Quistes radiculares bilaterales.

Impresión:
Nódulos pulmonares bilaterales, algunos de aspecto indeterminado y otros de aspecto benigno. Hernia hiatal.